Informe de TC de tórax

Hallazgos:
Árbol traqueo-bronquial principal permeable. Pulmones adecuadamente insuflados. Áreas de atenuación en vidrio esmerilado en ambos campos pulmonares, de predominio basal. No se observa evidencias de fibrosis. Nódulo sólido subpleural, de 4,5 mm en la língula (IMG 91). Nódulo subsolido de 7 mm en el segmento basal lateral del LII (imagen 97) Superficies pleurales y pericardio sin alteraciones. Corazón de tamaño normal. Grandes vasos mediastínicos de trayecto y calibre normales. El tronco de la arteria pulmonar mide 27 mm Algunos linfonodos mediastinicos paratraqueales y aortopulmonares discretamente aumentados de tamaño. No se observa dilatación del esófago. Esqueleto torácico sin lesiones.

Impresión:
Enfermedad pulmonar difusa con patrón predominante en vidrio esmerilado y sin evidencias de fibrosis. Dado el antecedente de esclerosis sistemica posiblemente corresponde a Neumonia intersticial no especifica (NSIP). Pequeños nodulos pulmonares de naturaleza indeterminada.